Tomografía computada de tórax

Descripción de hallazgos:
Examen técnicamente limitado por presencia de artefacto de movimiento. Árbol traqueo-bronquial principal permeable. Tubo orotraqueal insinuado en bronquio fuente derecho. Se observa reexpansión casi completa del pulmón izquierdo asociado a condensación en los segmentos basales de ambos lóbulos inferiores y enfisema centrolobulillar mayor en lóbulos superiores. Leve derrame pleural bilateral mayor a derecha. Corazón de tamaño normal. Pericardio sin alteraciones. Grandes vasos mediastínicos de trayecto y calibre normales. Pequeñas placas ateromatosas calcificadas en arco aórtico. No se observan linfonodos mediastínicos aumentados de tamaño. Vía venosa central ingresando por vena subclavia derecha y con su extremo distal en la vena cava superior. Sonda enteral avanzada a estómago. Esqueleto torácico sin lesiones.

Impresión:
Adecuada reexpansión del pulmón izquierdo con tubo endotraqueal insinuado a nivel del rigen del bronquio fuente derecho Condensación de los segmentos basales de ambos lóbulos inferiores. Derrame pleural bilateral mayor a derecha. Enfisema centrolobulillar difuso.